Tomografía computada de tórax

Hallazgos:
Tronco de arteria pulmonar de calibre normal. Ramas intrapulmonares permeables, sin evidencia de tromboembolismo. Aorta torácica parcialmente opacificada, sin alteraciones parietales. Corazón de tamaño normal, no observo dilatación de VD. Tráquea y bronquios centrales permeables, consolidación retráctil del segmento apical posterior del lóbulo superior izquierdo. Pequeñas opacidades centrolobulillares en el lóbulo superior derecho, y ambos lóbulos inferiores posiblemente de origen inflamatorio. Pequeño foco de condensación central en el lóbulo medio. Derrame pleural izquierdo asociado a realce lineal de la pleura. Linfoadenopatías paratraqueales, en hilio pulmonar izquierdo, supradiafragmática izquierda, y para esofágicas. Hernia hiatal por deslizamiento.

Impresión:
Examen negativo para tromboembolismo pulmonar. Consolidación lóbulo superior izquierdo. Derrame pleural izquierdo. Extensos focos de bronquiolitis en ambas bases pulmonares. Hernia hiatal. Adenopatías hiliares y mediastínicas.